INFORME DE TC DE TÓRAX

HALLAZGOS:
Árbol tráqueo-bronquial principal permeable. El bronquio fuente izquierdo persiste estenótico, con oclusión de los bronquios lobares superior e inferior. Catéter del reservorio de quimioterapia que ingresa por vena braquicefálica izquierda, presentando un trombo excentrico, que se extiende hasta la vena cava superior, la cual presenta leve realce y pequeños vasos en su interior. La vena yugular común se observa dilatada y sin opacificarse con el medio de contraste. Persisten las colaterales hacia vena cava inferior, a través de venas mamarias internas y perivertebrales. La masa pulmonar infiltrativa del pulmón izquierdo aumentado de tamaño, con completa obliteraci[on del bronquio lobar inferior y mayor compromiso principalmente hacia los segmentos basales de este lóbulo. Los múltiples nódulos pulmonares metastásicos bilatarales han aumentado de número y de tamaño. Engrosamiento septal, peribroncovascular confluente en lóbulo superior y perihiliar del lóbulo inferior derecho, de mayor tamaño que en estudio previo. Infiltración de densidad de partes blandas peritraqueal y ambos bronquios pulmonares de similares características que en estudio previo. Derrame pleural moderado a derecho y leve a izquierda, sin variaciones significativas. Corazón de tamaño normal. Derrame pericárdico leve. Adenopatías periaorticas e interaórtocava.

IMPRESIÓN:
Neoplasia pulmonar avanzada, con mayor compromiso que en estudio previo, principalmente hacia los segmentos basales posteriores del lóbulo inferior izquierdo y del lóbulo superior derecho. Progresión en número y tamaño de nódulos metastáticos bilaterales. Trombosis yugular derecha. Trombosis tumoral de la vena cava superior, con desarrollo de circulación colateral Derrame pericárdico leve.